Tomografía computada de tórax

ANTECEDENTE CLINICO: obs sindrome linfoproliferativo Árbol tráqueo bronquial principal permeable. Persiste el aumento de grosor de septos interlobulillares en ambos pulmones y la presencia de pequeños focos de aumento de la densidad en vidrio esmerilado de distribución centro - lobulillar principalmente a nivel de la língula. Estos últimos presentan cambios con respecto a examen previo, con resolución de algunos y aparición o aumento de otros. Discreto aumento de grosor del intersticio axial central. No observo foco de condensación. Mínimo derrame pleural a derecha. No se observa adenopatías mediastínicas. Aorta torácica de calibre normal con placas ateromatosas calcificadas parietales. Arteria pulmonar de calibre normal. Corazón de tamaño normal. Adenopatías axilares bilaterales.

Impresión:
Aumento de grosor del intersticio axial y periférico, de carácter inespecífico. Adenopatías axilares.